TC de tórax
Descripción de hallazgos: Examen técnicamente adecuado, con buena opacificación de la arteria pulmonar y sus ramas. No se observan defectos de llene en el árbol arterial pulmonar compatibles con trombos. En particular, ya no se observa los trombos visualizados en examen previo. Disminución de calibre del tronco de la arteria pulmonar respecto de examen previo, con una relación arteria pulmonar/aorta igual a 1. La arteria pulmonar mide 24 mm en la actualidad, siendo previamente de 31 mm. Cámaras cardiacas de tamaño conservado, con relación VD/VI < 1. Grandes vasos mediastínicos sin alteraciones. No se observan linfonodos mediastínicos aumentados de tamaño. Superficies pleurales y pericardio sin alteraciones. Árbol traqueo-bronquial principal permeable. No se observan focos de condensación. Finas bandas atelectásicas bilaterales. Esqueleto torácico sin lesiones destructivas.
Impresión: Examen sin evidencias de tromboembolismo pulmonar en la actualidad. Recanalización completa de los defectos tromboembólicos y resolución de la dilatación de la arteria pulmonar respecto del control previo.